Tomografía computada de tórax

Descripción de hallazgos:
Árbol traqueo-bronquial principal permeable. Pulmones sin imágenes de condensación. Pequeños nódulos sólidos bilaterales de distribución aleatoria (7), el mayor de 4 mm en el segmento basal anterior del lóbulo inferior derecho. Superficies pleurales y pericardio sin alteraciones. Corazón de tamaño normal. Grandes vasos mediastínicos de trayecto y calibre normales. No se observan linfonodos mediastínicos aumentados de tamaño. Esqueleto torácico sin lesiones infiltrativas. Elementos degenerativos en columna dorsal. Calcificación puntiforme en región mamaria izquierda.

Impresión:
Pequeños nódulos bilaterales de naturaleza indeterminada.